Tomografía computada de tórax

Hallazgos:
Vía aérea principal permeable. Han desaparecido los focos de condensación con signo de halo reverso vistos en el examen previo, quedando como residuo tenues opacidades en vidrio esmerilado en su lugar. Han aparecido otros dos focos de condensación, en el segmento superior y basal posterior del LII. El nódulo paracisural del segmento posterior del lóbulo superior derecho mide actualmente 8 mm, sin cambios significativos. No se observa derrame ni engrosamientos pleurales. Corazón de tamaño normal. Grandes vasos del mediastino de calibre normal. Las adenopatías mediastínicas no presentan cambios significativos respecto a examen previo.

Impresión:
Desaparición de focos de condensación previos y aparición de al menos dos focos nuevos en el LII. En el espectro de enfermedades con condensaciones pulmonares migratorias, considerar la posibilidad de neumonía organizada, neumonia eosinófila y vasculitis. Nódulo paracisural derecho, estable.